TC DE TÓRAX
HALLAZGOS: Árbol traqueo-bronquial principal permeable. Pulmones adecuadamente insuflados, sin imágenes de condensación ni nódulos. Superficies pleurales y pericardio sin alteraciones. Corazón de tamaño normal. Grandes vasos mediastínicos de trayecto y calibre normales. No se observan linfonodos mediastínicos aumentados de tamaño. Esqueleto torácico sin lesiones de aspecto agresivo. Discreto engrosamiento parietal circunferencial del tercio proximal del esófago torácico. No se identifican neumomediastino.
IMPRESIÓN: TC de tórax sin hallazgos patológicos. Discreto engrosamiento parietal circunferencial del tercio proximal del esófago torácico, inespecífico.